TOMOGRAFÍA COMPUTADA DE TÓRAX

DESCRIPCIÓN DE HALLAZGOS:
Masa pulmonar de 7 cm en el lóbulo superior derecho, comprometiendo segmento apical y posterior, con pequeñas áreas de necrosis central, y una calcificación, la masa contacta la pared torácica a nivel del vértice pulmonar, sin evidencia categórica de invasión, e invade el mediastino en la región para-traqueal derecha por detrás de la vena cava superior, a nivel del cayado de la vena ácigos el cual aparece ocluido. Enfisema pulmonar de carácter moderado, distribución centro-lobulillar predominante en lóbulos superiores. Hay invasión por contigüidad de la rama lobar superior de la arteria pulmonar. Nódulos inferiores a 4 mm en plano cisural derecho, segmento lingular inferior. Adenopatías confluentes en la región para-esofágica, ventana aorto pulmonar, subcarinales, hilio pulmonar derecho, prevasculares y peri aórticas inferiores. Aorta y arteria pulmonar principal de calibre y trayecto normal. Corazón de tamaño conservado, no hay derrames pleural ni pericárdico. No observo lesiones óseas.

IMPRESIÓN:
Compatible con neoplasia broncogénica de lóbulo superior derecho con extensión nodal ipsi y contralateral. Diminutos nódulos pulmonares de aspecto indeterminado. Enfisema pulmonar moderado.